TC de tórax
Descripción de hallazgos: Tráquea y bronquios permeables, de calibre normal. Enfisema pulmonar centrolobulillar y paraseptal mayor en los lóbulos superiores. No se observan focos de condensación ni nódulos sospechosos. No se observa derrame pleural. Grandes vasos del mediastino de trayecto y calibre conservado. Corazón de tamaño normal. No se observan adenopatías hiliares o mediastínicas. Estructura ósea de aspecto normal.
Impresión diagnóstica: Examen sin hallazgos sugerentes de diseminación secundaria en el tórax.